Informe de TC de tórax
Hallazgos: Árbol tráqueo-bronquial principal permeable. Engrosamiento de la pared bronquial en segmentos basales posteriores del lóbulo inferior derecho. Foco de opacidad en vidrio esmerilado del segmento basal posterior del LID, periférico. No se identifican nódulos pulmonares mayores de 3mm. No se observa derrame pleural. Linfonodos mediastínicos aumentados de tamaño. Grandes vasos mediastínicos de trayecto y calibre normal. Corazón de tamaño normal sin derrame pericárdico. Reservorio de quimioterapia con extremo distal del catéter en aurícula derecha. Adenopatías axilares bilaterales sin cambios significativos. Adenopatías cervicales inferiores. Lesión esclerótica en segundo arco costal izquierdo de naturaleza indeterminada. No se observan un evidente rasgo de fractura a este nivel.
Impresión: Adenopatías mediastínicas axilares y cervicales inferiores sin cambios significativos. Foco de vidrio esmerilado de aspecto inflamatorio basal derecho.